Informe de TC de tórax
Hallazgos: Masa pulmonar en el vértice del lóbulo superior derecho de 7 cm. de diámetro con infiltración de partes blandas adyacentes. Hacia craneal, engloba los vasos subclavios, parte de la vena yugular derecha y los musculos escalenos anterior y medio, con invasión del espacio entre ellos, lo que sugiere compromiso del plexo braquial. Hacia medial invade el tejido adiposo mediastínico y contacta con la pared de la tráquea y tronco venoso braquiocefálico derecho. Atelectasia del segmento superior del lóbulo inferior derecho así como del segmento anterior y posterior del lóbulo superior derecho, todas ellas con desviación de las estructuras bronco vasculares hacia el mediastino ¿secuelas de neumonitis actínica?. Las paredes de las estructuras bronquiales del hilio derecho se observan engrosadas. Nódulo de 9 mm. de diámetro en el segmento ápico posterior del lóbulo superior izquierdo. Nodulo de 6 mm en el segmento apicoposterior del lobulo superior izquierdo. Nódulos pulmonares calcificados de aspecto residual. Acentuado compromiso enfisematoso difuso bilateral. El árbol tráqueo bronquial principal se observa permeable. Abundantes placas calcificadas en las paredes aórticas. El tronco de la arteria pulmonar se observa dilatado. No se observa linfonodos mediastínicos aumentados de tamaño. Cámaras cardíacas de tamaño normal. No se observa derrame pleural.
Impresión diagnóstica: para comparar . Enfisema pulmonar. Nódulos pulmonares de naturaleza indeterminada.